TC de tórax
Hallazgos: Árbol tráqueo-bronquial principal permeable. Ha desaparecido el nódulo en vidrio esmerilado de la porción medial del segmento superior del lóbulo inferior derecho y los dos nódulos subsólidos de 3 mm de los segmentos apical y anterior del lóbulo superior derecho. Persisten dos pequeños nódulos de 3 mm en los segmentos basales anteromedial y lateral del lóbulo inferior izquierdo sin cambios respecto a estudio previo. No se observa imágenes de condensación. Superficies pleurales y pericardio sin alteraciones. Corazón de tamaño normal. Grandes vasos mediastínicos de trayecto y calibre normal, permeables. No se observa linfonodos mediastínicos aumentados de tamaño. Esqueleto torácico sin lesiones infiltrativas ni destructivas evidentes.
Impresión: Desaparición de los nódulos pulmonares subsólidos derechos y pequeños nódulos pulmonares en lóbulo inferior izquierdo estables en tamaño.